Informe de TC de tórax
Hallazgos: Traquea y bronquios principales permeables. Parénquima pulmonar adecuadamente insuflado. No observo imágenes de condensación ni nódulos pulmonares. Superficies pleurales lisas, sin derrame. Grandes vasos mediastínicos de trayecto y calibre conservado. Corazón de tamaño normal. Pericardio sin alteraciones. No observo linfonodos mediastínicos mayores de 10mm. Elementos de sutura densos a nivel cardial.
Impresión: Examen sin hallazgos de significado patológico.